INFORME DE TC DE TÓRAX
DESCRIPCIÓN DE HALLAZGOS: Vía aérea principal permeable. No se observa focos de condensación ni nódulos pulmonares de carácter sospechoso. Leve retículo subpleural bibasal asociado algunas bronquiolectasias por tracción, no se observa panal. Engrosamiento septal liso pulmonar bilateral con leve predominio basal, asociado a tenues opacidades en vidrio derivado. Quiste aéreo de 21 mm peribroncovascular en el segmento basal posterior del lóbulo inferior derecho, inespecífico. No se observa derrame pleural. Ascenso diafragmático derecho con ascenso del tejido adiposo intraabdominal al tórax, que determina leve desplazamiento del corazón hacia la izquierda. Grandes vasos mediastínicos de calibre normal, con calcificaciones parietales en aorta y troncos supraaórticos. Corazón con dilatación de la aurícula izquierda. Extensas calcificaciones en arterias coronarias. No se observa derrame pericárdico. Linfonodos paratraqueales superiores e inferiores derechos levemente aumentado de tamaño hasta 11 mm. No se observa lesiones óseas destructivas. Secuelas de fracturas costales anteriores derechas.
IMPRESIÓN: Mínimos cambios fibróticos pulmonares bibasales. Algunos signos de edema pulmonar. Dilatación de la aurícula izquierda. Ateromatosis aortocoronaria.